Hallazgos: Adecuada representación de territorio arterial pulmonar, con la inyección de contraste endovenoso. Hay moderado artefacto de movimiento respiratorio que limita la evaluación de ramas distales. Se identifican pequeños defectos de llene subsegmentarios lingular inferior, y anterior para el lóbulo superior derecho, sugerentes de tromboembolismo. No se identifica defectos de llene de ramas principales ni lobares. Secreciones ocupando parcialmente del bronquio principal derecho. El diámetro de la arteria pulmonar es de 3.1 cm. La relación de diámetro entre ventrículo derecho y ventrículo izquierdo es menor a 1. Aorta torácica de calibre normal, con finas calcificaciones del cayado. No observo derrame pericàrdico. Derrame pleural bilateral de leve cuantía. Condensación atelectásica de segmentos basales de ambos lóbulos inferiores, con broncograma aéreo. Sonda enteral de alimentación por esófago torácico con extremo distal dirigido al abdomen. Vías venosas centrales por vía subclavia izquierda con extremo distal en vena cava superior.
Impresión: Tromboembolismo pulmonar de nivel subsegmentario, no observo signos de sobrecarga del ventrículo derecho. Dilatación de la arteria pulmonar sugerente de hipertensión pulmonar. Condensación atelectásica de aspecto pasiva de ambos lóbulos inferiores, derrame pleural bilateral de leve cuantía.